HALLAZGOS:
Traquea y bronquios principales permeables. Campos pulmonares bien expandidos. En el segmento basal posterior del lóbulo inferior derecho se identifica un foco de condensación asociado a múltiples opacidades en vidrio esmerilado bilaterales, de mayor representación hacia el aspecto posterior de ambos campos pulmonares, en especial en los segmentos basal lateral y superior del lóbulo inferior derecho, medial del lóbulo medio, posterior del lóbulo superior derecho, superior de la língula y basales del lóbulo inferior izquierdo. Se observa numerosos nódulos pulmonares bilaterales, de mayor representación en segmento posterior del lóbulo superior derecho que mide 7 mm, en el segmento basal lateral del lóbulo inferior derecho de 7 mm, segmento superior del mismo lóbulo de 5 mm de diámetro, segmento inferior de la língula de 8 mm, segmento basal anteromedial del lóbulo inferior izquierdo de 6 mm y segmento basal posterior del mismo lóbulo de 5 mm de diámetro. No se observa derrame pleural ni linfonodos mediastínicos mayores de 10 mm de diámetro. Corazón de tamaño normal. No hay derrame pericardio. Aorta y ramas principales permeables, de calibre conservado. En vena yugular interna derecha y en relación al sitio de ingreso de CVC (el cual posee su extremo distal a nivel de vena cava superior), se identifica un defecto de llenado compatible con trombo. Tubo endotraqueal ubicado a aproximadamente 5.5 cm.de la carina.

IMPRESIÓN DIAGNÓSTICA:
Foco de condensación basal derecho asociado a múltiples imágenes en vidrio esmerilado de acuerdo a lo descrito, que impresionan en el contexto de proceso infeccioso y menos probablemente hemorragia alveolar. Nódulos pulmonares bilaterales compatibles con implantes secundarios. Trombosis de la vena yugular interna derecha.